TC de tórax
Descripción de hallazgos: Tráquea y bronquios principales permeables. Pulmones adecuadamente insuflados. No se observan focos de condensación. Pequeños nódulos pulmonares bilaterales de aspecto benigno, sin cambios respecto a tomografía previa del 15/05/2015. Nódulo de 3 mm en LID (imagen 108) sin cambios. Pleura y pericardio de aspecto normal. Corazón de tamaño normal. Grandes vasos mediastínicos de trayecto y calibre conservado. Linfonodos mediastínicos e hiliares de aspecto normal. Esqueleto torácico sin lesiones traumáticas ni infiltrativas evidentes.
Impresión: Nódulos pulmonares estables.